Tomografía computada de tórax

Descripción de hallazgos:
Examen técnicamente adecuado, con buena opacificación de la arteria pulmonar y sus ramas. Defecto de llene central de la arteria pulmonar derecha, hipodenso, el cual se extiende hacia las ramas del lóbulo superior, medio e inferior. Asimismo hay un defecto de llene periférico hipodenso en las ramas de la língula y segmentos basales del lóbulo inferior izquierdo. Tronco de la arteria pulmonar de 30 mm de diámetro. Cámaras cardiacas de tamaño conservado, con relación VD/VI mayor de 1 Grandes vasos mediastínicos sin alteraciones. No se observan linfonodos mediastínicos aumentados de tamaño. Superficies pleurales y pericardio sin alteraciones. Árbol traqueo-bronquial principal permeable. Pulmones adecuadamente insuflados, sin imágenes sugerentes de infarto pulmonar, de condensación ni nódulos. Esqueleto torácico sin lesiones traumáticas ni infiltrativas evidentes.

Impresión:
Tromboembolismo pulmonar agudo bilateral, con compromiso central de la arteria pulmonar derecha y ramas segmentarias bilateral; con signos de sobrecarga derecha. Dilatación del tronco de la arteria pulmonar. Nota: Se avisó a médico tratante, a las 16:15 hrs del 11/08/2016